Descripción de hallazgos:
Se compara con tomografia computada previa del 13.09.2011 Las opacidades en vidrio esmerilado residuales prácticamente han desaparecido. No se han agregado nuevas zonas de atenuación en vidrio esmerilado ni focos de condensación. Árbol tráqueo-bronquial principal permeable. Grandes vasos mediastínicos de trayecto y calibre normal. No se observa derrame pleural. No se observa linfonodos mediastínicos aumentados de tamaño. Corazón de tamaño normal, con derrame pericardico laminar.

Impresión diagnóstica:
Derrame pericardico leve. Sin evidencias de reactivación de la hemorragia alveolar.